INFORME DE TC DE TÓRAX

HALLAZGOS:
Árbol traqueo-bronquial principal permeable, con engrosamiento bronquial y signos de obstrucción mucosa de un bronquio subsegmentario para el segmento basal posterior del LII, determinando atelectasia - condensación subsegmentaria. Se asocia a pequeñas opacidades centrolobulillares con configuración de ¨árbol en brote¨ adyacentes. No se aprecian otras imágenes de condensación. No se identifican nódulos de aspecto sospechoso. Superficies pleurales y pericardio sin alteraciones. Corazón de tamaño normal. Grandes vasos mediastínicos de trayecto y calibre normales. No se observan linfonodos mediastínicos aumentados de tamaño. Esqueleto torácico sin lesiones óseas traumáticas ni infiltrativas evidentes.

IMPRESIÓN:
Pequeño foco de condensación - atelectasia subsegmentaria basal izquierda asociada a signos de bronquiolitis infecciosa.